DESCRIPCIÓN DE HALLAZGOS:
Tráquea y bronquios fuentes permeables. Lobectomía inferior izquierda. No se observa alteraciones del muñón. No se observa imágenes de condensación. Nódulo de 4 mm en segmento posterior de lóbulo superior derecho, benigno (calcificado). Nódulo en vidrio esmerilado de 6 mm en el segmento ápicoposterior del lóbulo superior izquierdo (imagen 94). Nódulo sólido de 6 mm en segmento ápicoposterior del lóbulo superior izquierdo (imagen 125). Nódulo en vidrio esmerilado de 3.5 mm en segmento ápicoposterior del lóbulo superior izquierdo (imagen 139). Nódulo subpleural de 2 mm en el segmento superior del lóbulo inferior derecho (imagen 148). Todos los nódulos descritos no han variado de tamaño respecto a examen previo. Grandes vasos mediastínicos permeables y de calibre normal. Aorta y tronco supraaórticos elongados. Corazón de tamaño normal. No se observa linfonodos mediastínicos mayores de 10 mm. Engrosamiento de la cuerda vocal derecha.

IMPRESIÓN:
Nódulos pulmonares izquierdos sólidos y en vidrio esmerilado de naturaleza indeterminada, estables en tamaño. Lobectomía inferior izquierda. Engrosamiento de la cuerda vocal derecha, lo que se sugiere estudiar dirigidamente.